TC de tórax

Descripción de hallazgos:
Via aerea principal permeable. No se observan focos de condensacion. Enfisema de predominio paraseptal en segmentos superiores asociada a densidades reticulares adyacentes. Opacidades reticulares perifericas subpleurales, bronquiolectasias por traccion y tenue vidrio esmerilado, que compromete principalmente lobulos inferiores. Nodulo subpleural alargado de 5 mm en el segmento anterior del LDS imagen 57 Nodulo de 4 mm en el segmento posterior del LSD imagen 70 Nodulo subpleural alargado de 6 mm en el segmento apicoposterior del LSI imagen 66 Nodulo adosado a la cirura menor de 5 mm Imagen 76. No se aprecia derrame pleural ni neumotorax. Silueta cardiaca y vasos mediastinicos de tamaño normal. Linfonodos mediastinicos e hiliares de forma y tamaño normales. Leves cambios degenerativos de columna dorsal, sin lesiones oseas de aspecto agresivo.

Impresión diagnóstica:
Nodulos pulmonares solidos de aspecto indeterminado. Enfermedad pulmonar difusa con elementos de fibrosis asociada a enfisema con densidades reticulares adyacentes, lo que sugiere una bronquiolitis respiratoria con fibrosis, entidad asociada al tabaco. Moderado enfisema.